HALLAZGOS:
Tráquea y bronquios principales de calibre normal, permeables. No se identifica imágenes de condensación ni nódulos pulmonares sospechosos. No hay evidencias de derrame pleural ni pericárdico. Corazón de tamaño normal. Grandes vasos mediastínicos de calibre y trayecto normales. No se identifica adenopatías mediastínicas. No se identifican lesiones óseas de carácter traumático ni infiltrativas evidentes Nódulo tiroideo izquierdo de 7 mm.

IMPRESIÓN:
Examen sin evidencias de lesiones traumáticas. Pequeño nódulo tiroideo izquierdo.